HALLAZGOS: Vía aérea principal permeable. Atelectasias subsegmentarias bibasales. No se observan focos de condensación ni nódulos pulmonares mayores de 6 mm. Superficies pleurales y pericardio sin alteraciones. Corazón de tamaño normal. Leve dilatación aneurismática de la aorta ascendente. El resto de los grandes vasos mediastínicos presentan calibre normal. Ateromatosis calcificada coronaria, aórtica y de troncos supraaórticos. No se observan linfonodos mediastínicos aumentados de tamaño. Esqueleto torácico sin lesiones destructivas, con cambios degenerativos intervertebrales dorsales multisegmentarios .
IMPRESIÓN DIAGNÓSTICA: Leve dilatación aneurismática de aorta ascendente. Atelectasia subsegmentarias bibasales. Ateromatosis aortocoronaria calcificada.